Tomografía computada de tórax
Hallazgos: Catéter venoso subclavio derecho con extremo distal en vena cava superior. Tubo traqueal con extremo distal a 15mm de la carina. Árbol tráqueo-bronquial principal permeable. Grandes vasos mediastínicos de trayecto y calibre normal. Pulmones bien insuflados. Grandes focos de condensación que comprometen a ambos lóbulos inferiores y al segmento posterior del lóbulo superior derecho. Pequeñas opacidades nodulares centrolobulillares en ambos campos pulmonares. No se observa derrame pleural. Adenopatía pretraqueal de 11mm. Corazón de tamaño normal. Sonda enteral con extremo distal a nivel de unión gastroesofágica.
Impresión diagnóstica: Focos de condensación multilobar, asociado a pequeñas opacidades nodulares, no presentes en examen previo, plantean neumonia multifocal. Adenopatía pretraqueal de 11mm.